TC DE TÓRAX
ANTECEDENTES CLÍNICOS: Secuelas de TBC.
HALLAZGOS: Tráquea y bronquios principales permeables. Traqueocele en el aspecto posterolateral derecho de tráquea proximal. Discreta disminución de volumen del lóbulo superior izquierdo, asociado a densidades irregulares y lineales de aspecto cicatricial y dilatación de estructuras bronquiales en el segmento apicoposterior. Una de las lesiones de aspecto cicatricial tiene morfología estrellada y presenta una calcificación en su espesor (imagen 25). Nódulo calcificado de aspecto benigno en el segmento superior del lóbulo inferior izquierdo. Grandes vasos mediastínicos de trayecto y calibre normales. Pequeñas placas calcificadas en las paredes aórticas. No se observa linfonodos mediastínicos aumentados de tamaño. Corazón de tamaño normal. Pericardio fino. Hemangioma. en el cuerpo vertebral dorsal D9. Deformidad en cuña de la primera vértebra lumbar por aplastamiento de su plataforma superior. Acentuación de la cifosis dorsal.
IMPRESIÓN: Tráquea se le. Lesión de aspecto cicatricial en el lóbulo superior izquierdo. Ateromatosis aórtica